TC de tórax
Hallazgos: Artefacto de movimiento. Adecuada opacificación de la arteria pulmonar y sus ramas. Defecto de llene central en ramas segmentarias de la arteria pulmonar para los segmentos anterior, apical y posterior del LSD, segmento medial del LM y segmento superior del LID. Tronco de la arteria pulmonar de 27 mm de diámetro. Aorta de calibre y trayecto normal. Ateromatosis cálcica aórtica y de vasos supra aórticos. Cámaras cardiacas de tamaño conservado, con relación VD/VI < 1. Calcificaciones coronarias. Pericardio sin alteraciones. No se observan linfonodos mediastínicos aumentados de tamaño. Derrame pleural moderado bilateral, sin signos de tabicación. Vidrio esmerilado en segmentos anteriores de ambos lóbulos superiores que puede ser secundario a movimiento. Opacidad nodular de 5 mm en el segmento basal anterior del LID (imagen 205). Atelectasias parciales bibasales asociadas a vidrio esmerilado adyacente y subsegmentaria en LSI. Árbol traqueo-bronquial principal permeable. Esqueleto torácico sin lesiones traumáticas ni infiltrativas evidentes.
Impresión: Tromboembolismo pulmonar agudo de ramas segmentarias en lóbulos superior y medio derechos. Moderado derrame pleural bilateral. Ateromatosis aorto-coronaria y de vasos supra aórticos. Opacidad nodular de 5 mm enel LID. Atelectasias pasivas bibasales.